Hallazgos: Se obtuvo adecuada representación de la aorta torácica con inyección de contraste endovenoso, en la adquisición sin contraste no se ve signos de hematoma mural aórtico. La aorta ascendente es de configuración normal y presenta un calibre máximo de 3,4 cm, arco aórtico de calibre y configuración habitual. Aorta descendente presenta un calibre uniforme de 2,4 cm. Hay numerosas placas ateromatosas mixtas en el arco y la aorta descendente que no estenosan en lumen, son de superficie ligeramente irregular, sin imágenes de úlcera. No se observa flap de disección. Arteria pulmonar de calibre normal. No se observa defectos de llene hasta el nivel segmentario. Moderado aumento de tamaño de silueta cardíaca con dilatación ántero-apical. Moderado derrame pericárdico. Hay imagen de stent en la arteria descendente anterior. Hipodensidad y dilatación del miocardio anteroseptoapical del VI en adquisición postcontraste. Imagen paratraqueal inferior derecha con muy escaso realce tras la administración de contraste por lo que impresiona corresponder a un receso pericárdico En el parénquima pulmonar no se encontró masas ni nódulos pulmonares, fenómenos atelectásicos bibasales por hipoventilación. Cortes abdominales muestran calculo vesicular.
Impresión: Sin evidencia de aneurisma aórtico. Moderada ateromatosis del arco y la aorta descendente. Infarto anteroseptoapical. Leve derrame pericárdico. Colelitiasis.